Tomografía computada de tórax
Hallazgos: Árbol traqueo-bronquial principal permeable. Leve engrosamiento bronquial con escasas impactaciones mucosas distales. Persisten las opacidades focales irregulares en el segmento ápico-posterior del LSI, posterior del LSD y apical del LII, sin cambios. Ha aparecido un nódulo sólido de 5 mm en el segmento basal lateral del LID (imagen 110). El resto de los nódulos sólidos que se controlan, miden 5 mm en el segmento apicoposterior del LSI (im 39) y 3 mm en el segmento basal posterior del LII (im 64), sin cambios. Existen otros nódulos menores de 4 mm, también sin variaciones. Superficies pleurales y pericardio sin alteraciones. No se observa derrame pleural. Corazón de tamaño normal. Grandes vasos mediastínicos de calibre normal. Arteria subclavia derecha aberrante, como variante constitucional. No se observan linfonodos mediastínicos aumentados de tamaño. Adenopatías cervicales inferiores izquierdas de hasta 14 mm de diámetro menor que previamente medían hasta 7 mm. Esqueleto torácico sin lesiones traumáticas ni infiltrativas evidentes. Quiste renal izquierdo con contenido denso conocido, sin cambios.
Impresión: Aparición de un nuevo nódulo basal derecho, según lo descrito. Control de nódulos pulmonares, con estabilidad de los nódulos conocidos. Adenopatías cervicales inferiores izquierdas.